TOMOGRAFÍA COMPUTADA DE TÓRAX
HALLAZGOS: Examen técnicamente adecuado, con buena opacificación de la arteria pulmonar y sus ramas. No se observan defectos de llene endovasculares en el árbol arterial pulmonar compatibles con trombos. Tronco de la arteria pulmonar de 36 mm de diámetro. Relación VD/VI mayor a 1, ambos por sobre el rango normal. Aorta torácica elongada con múltiples placas ateromatosas cálcicas en sus paredes. Linfonodos mediastínicos de tamaño normal. Corazón de tamaño aumentado Superficies pleurales y pericardio sin alteraciones. Árbol traqueo-bronquial principal permeable. Pulmones adecuadamente insuflados, sin imágenes de condensación ni nódulos. Fractura del cuello humeral izquierdo.
IMPRESIÓN: Examen sin evidencias de tromboembolismo pulmonar. Signos sugerentes de hipertensión pulmonar. Ateromatosis cálcica de la aorta torácica. Fractura del cuello humeral izquierdo.